Hallazgos:
Árbol traqueo-bronquial principal permeable. Leve dilatación bronquial cilíndrica difusa bilateral, mayor en las bases, con algunas impactaciones mucosas. No se identifican imágenes de condensación ni nódulos sospechosos. Opacidades en vidrio esmerilado difusas bilaterales asociadas a algunas opacidades reticulares periféricas, sin panalización, bronquiectasias por tracción ni categórico gradiente craneocaudal. Trazas de enfisema centrolobulillar. Superficies pleurales y pericardio sin alteraciones. Corazón de tamaño normal. Grandes vasos mediastínicos de trayecto y calibre normales. Calcificaciones parietales aórticas. No se observan linfonodos mediastínicos ni axilares aumentados de tamaño. Esqueleto torácico sin lesiones infiltrativas. Leves cambios degenerativos de la columna dorsal. Secuela de fractura de la apófisis transversa derecha de L1.

Impresión diagnóstica:
Enfermedad pulmonar difusa no fibrosante, con predominio de vidrio esmerilado. Entre los diagnósticos diferenciales considerar neumonitis por hipersensibilidad y enfermedad colágeno - vascular. Algunas bronquiectasias bilaterales. Ateromatosis aórtica.